TC de tórax

Hallazgos:
Tubo traqueal bien posicionado, a 35 mm de la carina. Vía aérea central permeable. Engrosamiento difuso de los bronquios. Bronquiectasias cilíndricas por tracción y algunas quísticas en lóbulos superiores, particularmente en regiones apicales y anteriores, en el lóbulo medio y língula. Leve dilatación bronquial en lóbulos inferiores. Imágenes de impactación mucosa bronquial, que predominan hacía las bases pulmonares. En comparación con estudio previo ha aumentado el compromiso parenquimatoso determinado por vidrio esmerilado y áreas de condensación, siendo más evidente su progresión en el ápice pulmonar izquierdo, en segmentos superiores de ambos lóbulos inferiores, en segmento basal posterior del lóbulo inferior izquierdo, donde se aprecia el foco de condensación de mayor tamaño y en segmento basal anterior y lateral del lóbulo inferior derecho, donde ha aumentado principalmente en vidrio esmerilado. También los focos nodulares de relleno alveolar han aumentado levemente de tamaño y número, siendo más evidente en la base derecha. El patrón micronodular bilateral de distribución aleatoria no ha variado significativamente. Tronco de la arteria pulmonar dilatado, mide 33 mm. Corazón de tamaño normal. Pericardio fino, sin derrame. Aorta torácica de calibre normal, con placas ateromatosas mixtas en el arco y aorta descendente. También se identifican placas ateromatosas mixtas en arterias subclavias. Múltiples adenopatías calcificadas paratraqueales e hiliares bilaterales, paraaórticos, prevasculares y periesofágicos. Superficies pleurales con algunas placas pleurales calcificadas, sin cambios. No se aprecia derrame pleural. Algunos quistes subpleurales bilaterales. Esqueleto torácico sin lesiones.

Impresión diagnóstica:
Signos de enfermedad pulmonar difusa fibrosante, con aumento del compromiso por vidrio esmerilado. Focos de relleno alveolar e imágenes condensación, que han progresado respecto a estudio previo, impresionan corresponder a un proceso inflamatorio infeccioso sobreagregado. Numerosas adenopatías mediastínicas calcificadas, que acorde con antecedentes pueden estar en contexto de una TBC tratada. Resto del estudio sin nuevos hallazgos.